DESCRIPCIÓN DE HALLAZGOS: Tráquea y bronquios principales permeables. En parénquima pulmonar no se observa áreas de condensación ni signos de compromiso intersticial, tampoco masas pulmonares. Hay una pequeña opacidad periférica de amplia base pleural, de 5 mm. en el segmento superior del lóbulo inferior derecho. No observo derrame pleural ni pericárdico. Estructuras vasculares mediastínicas de calibre normal. No hay adenopatías mediastínicas.
IMPRESIÓN DIAGNÓSTICA: Pequeña opacidad nodular periférica del lóbulo inferior derecho, inespecifica.